Tomografía computada de tórax

Descripción de hallazgos:
Tráquea y bronquios permeables, de calibre conservado. Parénquima pulmonar de estructura normal, sin focos de condensación ni nódulos sospechosos. Superficies pleurales normales, sin derrame. Grandes vasos de trayecto y calibre conservado. Ateroesclerosis aórtica de cayado, troncos supraaórticos y de arterias coronarias. Corazón de tamaño normal. Pericardio sin alteraciones. Linfonodos hiliares y mediastínicos de tamaño normal.

Impresión diagnóstica:
Examen sin hallazgos sugerentes de diseminación secundaria en el tórax.